Hallazgos: Granulomas calcificados en parénquima pulmonar. Pequeño nódulo de 4 mm. del lóbulo inferior derecho no presenta cambios. No han aparecido otros nódulos en el parénquima pulmonar. En el mediastino los grandes vasos tienen configuración y calibre conservado. No se observan linfonodos mediastínicos aumentados de tamaño. Corazón de tamaño normal.
Impresión: Examen sin cambios al comparar con estudios previos.